DESCRIPCIÓN DE HALLAZGOS:
Árbol traqueo-bronquial principal permeable. Pulmones adecuadamente insuflados, sin imágenes de condensación ni nódulos. Enfisema centrolobulillar leve a moderado. Superficies pleurales y pericardio sin alteraciones. Corazón de tamaño normal. Aorta torácica trayecto y calibre conservado. Arteria pulmonar con diámetro en el límite de la normalidad, mide 30 mm Placas de ateroma parcialmente calcificadas de la aorta descendente. No se observan linfonodos mediastínicos aumentados de tamaño. No se observa lesiones óseas traumáticas ni infiltrativas evidentes.

IMPRESIÓN:
Enfisema pulmonar leve - moderado. Ateromatosis aórtica.